Hallazgos:
Pequeñas opacidades nodulares bilaterales sin cambios al comparar con estudio anterior. Bronquiectasias e impactación mucosa de la vía aérea en el lóbulo medio y língula, sin cambios al comparar con exámenes previos. Han aparecido algunas imágenes nodulares mal delimitadas en el segmento basal lateral y posterior del lóbulo inferior izquierdo posiblemente de origen inflamatorio. No se observa derrame pleural. Corazón y grandes vasos sin cambios. Leve cantidad de líquido pericárdico. Linfonodos hiliares y mediastínicos de tamaño normal.